Informe de TC de tórax
Descripción de hallazgos: Árbol traqueobronquial principal permeable. Nódulos pulmonares de hasta 4 mm, que han permanecido estables en número y tamaño con respecto a control previo. No observo nuevos nódulos pulmonares. No se identifica derrame pleural ni pericárdico. Corazón de tamaño normal. No se identifica adenopatías hiliares, mediastínicas ni axilares. Esqueleto óseo torácico visible sin alteraciones destructivas.
Impresión: Pequeños nódulos pulmonares, que permanecen estables. Resto sin cambios.